Descripción de hallazgos:
Árbol traqueo-bronquial principal permeable. Moderado a severo neumotórax izquierdo. Derrame laminar derecho asociado a pequeña atelectasia pasiva. Grandes vasos mediastínicos sin alteraciones. Linfonodos mediastínicos de tamaño normal. Corazón de tamaño normal Se identifica fractura de rasgo oblicuo del manubrio esternal. Fractura del arco posterior de la primera costilla y de los aspectos anteriores de las costillas 2, 3 y 4 izquierdas. Fractura de los aspecto anteriores de las costillas 2, 3 ,4 ,5, y 7 .

Impresión:
Moderado neumotórax izquierdo. Fractura de manubrio esternal. Fracturas costales bilaterales, según lo descrito. Derrame laminar derecho asociado a atelectasia pasiva.